Hallazgos: Árbol traqueo-bronquial principal permeable. Ha aparecido vidrio esmerilado periférico en LM y língula y, en menor medida, en los lóbulos inferiores. No se observa imágenes de condensación ni nódulos sospechosos. Cambios fibróticos periosteofíticos en la región medial del lóbulo inferior derecho. Superficie pleural y pericardio sin alteraciones. Corazón de tamaño normal. Grandes vasos mediastínicos de trayecto y calibre conservados. Lipoma adyacente a la vena cava inferior. No se identifica adenopatías mediastínicas según criterio de tamaño. No se observa lesiones óseas traumáticas ni destructivas. Cambios degenerativos de la columna dorsal. Reservorio de quimioterapia en hemitórax superior izquierdo con extremo en aurícula derecha.
Impresión: Estudio sin evidencia de diseminación torácica de primario conocido. Aparición de vidrio esmerilado periférico en el lóbulo medio y língula, pudiera corresponder a enfermedad pulmonar difusa inicial.